TC de tórax

Antecedentes clínicos:
Derrame pleural el año 2017. Neoplasia de cuerda vocal operado. Nódulo suprarrenal.

Hallazgos:
La tráquea cervical se observa desviada izquierda y disminuida levemente de calibre por un nódulo tiroideo de 33 x 30 mm, de estructura heterogénea con uso de contraste endovenoso. Engrosamiento pleural y opacidades atelectásicas periféricas derechas. En la región superior se observa un engrosamiento nodular de 8 mm. En el lóbulo medio se observa una opacidad nodular alargada parenquimatosa compatible con una atelectasia redonda. En ambas regiones inferiores destaca la presencia numerosos micronódulos, algunos agrupados y otros en disposición lineal, algunos calcificados. En el segmento superior del lóbulo inferior derecho se identifica una lesión nodular sólida de 24 mm de diámetro, de contorno irregular, lobulada, con prolongaciones a la superficie pleural adyacente. En su espesor observan calcificaciones gruesas. La densidad es heterogéna. Esta lesión no era evidente en un estudio anterior de abdomen del año 2017, sin embargo existía un derrame moderado y atelectasia a este nivel en ese examen. Superficie pleural izquierda normal. Aorta torácica de trayecto y calibre. Placas de ateroma de contornos irregulares y gruesas en el cayado y aorta descendente. Úlcera aterosclerótica profunda en la aorta descendente distal. Placas de ateroma en arterias coronarias. Arteria pulmonar de calibre normal. Corazón de de tamaño normal. Linfonodos mediastínicos de tamaño normal e hiliares derechos levemente prominentes. Estructura ósea sin lesiones destructivas o infiltrativas. Pequeña hernia diafragmática posterior izquierda.

Impresión:
Nódulo pulmonar en el LID sospechoso de una lesión neoplásica. Se sugiere considerar estudio histológico. Engrosamiento pleural derecho y atelectasia redonda en el lóbulo medio. Micronódulos basales bilaterales con aspecto de osificación pulmonar dendriforme. Nódulo tiroideo derecho. Aterosclerosis aórtica y coronaria.